HALLAZGOS:
Árbol traqueo-bronquial principal permeable. Artefacto por movimiento respiratorio, lo que limita la evaluación del parenquima pulmonar. No se observa imágenes de condensación. Nódulo de 3 y 4 mm subpleurales en el lóbulo medio (imagen 266 y 280). Otro nódulo de 4 mm en segmento basal lateral del lóbulo inferior derecho (imagen 305). Enfisema aislado en el lóbulo inferior izquierdo. Patrón de atenuación en mosaico en el lóbulo inferior derecho, inespecífico. Superficies pleurales y pericardio sin alteraciones. Corazón de tamaño normal, con relación VD/VI menor a 1. Defectos de llene centrales subsegmentarios en el lóbulo inferior derecho, compatibles con trombos. El tronco de la arteria pulmonar es de calibre normal. Resto de grandes vasos mediastínicos de trayecto y calibre normal. Tenues placas calcificadas en el arco aórtico. No se observa linfonodos mediastínicos mayores de 10 mm. Esqueleto torácico sin lesiones traumáticas ni destructivas. Nódulo en mediastino superior, paratraqueal izquierdo y adyacente a los vasos supraaórticos, que presenta realce heterogéneo, con una área hipodensa y pequeña calcificación periférica puntiforme, mide 15 x 21 x 26 mm. Presenta adecuado plano de clivaje con la tiroides.

IMPRESIÓN DIAGNÓSTICA:
Hallazgos compatibles con tromboembolismo pulmonar agudo subsegmentario del lóbulo inferior derecho, sin signos de sobrecarga del VD. Nódulo en mediastino superior, que pudiese corresponder a un nódulo tiroideo ectópico o a una adenopatía. Nódulos pulmonares derechos de naturaleza indeterminada.